Tomografía computada de tórax
Descripción de hallazgos: Árbol traqueo-bronquial principal permeable. Engrosamiento difuso de las paredes bronquiales. No se observa imágenes de condensación. Ha desaparecido la imagen nodular en vidrio esmerilado, localizada en el segmento posterior del LSD. Dos nódulos pulmonares pequeños ubicados en el segmento basal lateral del LII de 4 y 5 mm respectivamente, sin variación de tamaño (Imágenes 187 y 199). Superficies pleurales y pericardio sin alteraciones. Corazón de tamaño normal. Calcificaciones en arterias coronarias. Grandes vasos mediastínicos de trayecto y calibre normal. Como variante anatómica se observa arteria vertebral izquierda originada en el arco aórtico. Ateromatosis cálcica de la aorta y vasos supraaórticos. No se observa linfonodos mediastínicos aumentados de tamaño. Esqueleto torácico sin lesiones óseas traumáticas ni destructivas. Pequeña hernia diafragmática posterior izquierda con contenido adiposo. Colelitiasis, visto en estudio previo.
Impresión: Resolución del nódulo en vidrio esmerilado del lóbulo superior derecho. Pequeños nódulos pulmonares izquierdos de naturaleza indeterminada, sin cambios. Ateromatosis cálcica aórtica y coronaria. Colelitiasis.